INFORME DE TC DE TÓRAX

HALLAZGOS:
Se logra adecuada opacificación de arteria pulmonar y sus ramas segmentarias. No se observan defectos de llene sugerentes de trombos. Arteria pulmonar a nivel de la bifurcación es de calibre normal (26 mm). Cámaras cardiacas de tamaño normal, con relación VD/VI menor a 1, sin desviación septal. Grandes vasos mediastínicos de trayecto y calibre normal. Árbol tráqueo-bronquial principal permeable. Pulmones regularmente insuflados, sin imágenes de condensación. No se observa derrame pleural. No se identifica linfonodos mediastínicos aumentados de tamaño.

IMPRESIÓN:
Examen negativo para tromboembolismo pulmonar.